Hallazgos:
Tráquea y bronquios fuentes permeables. Discreto aumento de tamaño de la masa del segmento anterior del lóbulo superior izquierdo con extensión hiliar (de 60 a 63 mm en su dimensión mayor en el plano axial), determinando amputación de estructuras broncovasculares para dicho lóbulo. También hay aumento leve de tamaño de los nódulos pulmonares bilaterales, a modo de ej., un nódulo del segmento basal anterior del lóbulo inferior derecho mide 12 mm y medía 10 mm. No han aparecido focos de condensación. Derrame pleural laminar bilateral. Atelectasias bibasales. Trazas de enfisema centroacinar. Grandes vasos mediastínicos de calibre conservado. Calcificaciones en el plano valvular aórtico. Corazón de tamaño normal. No se observa derrame pericárdico. Adenopatía hiliar izquierda de 13 mm, sin cambios significativos. Catéter central izquierdo con extremo distal en vena cava superior. Osteolisis de D1 con despazamiento de fragmentos hacia el canal raquídeo, se asocia un componente de partes blandas prevertebral de 18 mm de espesor. Lesiones osteolíticas en elementos posteriores derechos de las vértebras cervicales inferiores.

Impresión:
Leve aumento de tamaño de la masa pulmonar de lóbulo superior izquierdo y de los nódulos pulmonares bilaterales. Resto sin cambios significativos.